Informe de TC de tórax

Hallazgos:
Se logra adecuado contraste a nivel de arteria pulmonar y ramas segmentarias. No se observan defectos de llene sugerentes de trombos. Arteria pulmonar a nivel de la bifurcación de calibre normal. Cámaras cardiacas de tamaño normal, sin desviación de septo y con relación VD/VI menor a 1. Árbol tráqueo-bronquial principal permeable. Grandes vasos mediastínicos de trayecto y calibre normal. Pulmones bien insuflados, sin imágenes de condensación ni nódulos sospechosos. Fenómenos hipoventilatorios en segmentos posteriores. No se observa derrame pleural. No se observa linfonodos mediastínicos aumentados de tamaño. Cambios post quirúrgicos en estómago.

Impresión diagnóstica:
Examen sin evidencias para tromboembolismo pulmonar.